INFORME DE TC DE TÓRAX
HALLAZGOS: Adecuado contraste de la arteria pulmonar y sus ramas; dilatación y defectos de llene en ramas para el segmento apical del lóbulo superior derecho compatibles con trombos. Tronco de la arteria pulmonar de calibre normal. Corazón de tamaño normal. No se observa derrame pericárdico. Calcificaciones en arterias coronarias. Aorta torácica permeable y de calibre normal, con algunas placas de ateroma parcialmente calcificadas parietales. Sonda enteral avanzada a abdomen. Catéter yugular derecho con extremo distal en vena cava superior. No se observa derrame pleural. Linfonodos cervicales inferiores izquierdos, paratraqueales superiores derechos, subaórticos, subcarinales e hiliares bilaterales aumentados de tamaño hasta 12 mm. Vía aérea principal permeable, algunas secreciones en el lumen de la tráquea. Tubo traqueal bien situado, a 20 mm de la carina. Bronquiectasia aislada en el segmento basal lateral del lóbulo inferior izquierdo. Leve enfisema pulmonar paraseptal. Focos de condensación que comprometen la periferia del segmento posterior del lóbulo superior derecho, lateral del lóbulo medio y, en mayor medida, el lóbulo inferior derecho; otros focos parcheados periféricos con leve respeto subpleural en los segmentos basales del lóbulo inferior izquierdo. Tenue vidrio esmerilado difuso pulmonar bilateral. Sin lesiones óseas de carácter agresivo. Adenopatías retroperitoneales hasta 16 mm de diámetro menor. Hígado aumentado de tamaño, con disminución difusa de la densidad. Contenido hiperdenso en el lumen vesicular, posiblemente barro biliar. Aparente lesión hipodensa exofítica anterior en el cuerpo pancreático, de 15 mm de diámetro transverso, no caracterizable en este estudio.
IMPRESIÓN DIAGNÓSTICA: Tromboembolismo pulmonar de aspecto agudo segmentario del lóbulo superior derecho, sin signos de sobrecarga ventricular derecha. Neumonía multifocal, con mayor compromiso a derecha. Vidrio esmerilado difuso pulmonar bilateral, que puede ser de origen inflamatorio - infeccioso. Adenopatías mediastínicas e hiliares bilaterales y retroperitoneales. Leve enfisema pulmonar. Ateromatosis aortocoronaria. Esteatosis hepática difusa.